Informe de TC de tórax

Hallazgos:
Se logra adecuado contraste a nivel de arteria pulmonar y ramas segmentarias. No se observan defectos de llene sugerentes de trombos. Arteria pulmonar a nivel de la bifurcación de calibre normal. Cámaras cardiacas de tamaño normal, sin desviación de septo y con relación VD/VI menor a 1. Árbol tráqueo-bronquial principal permeable. Grandes vasos mediastínicos de trayecto y calibre normal. Pulmones bien insuflados. Opacidades en vidrio esmerilado de predominio periferico y en ambas bases pulmonares. No se observa derrame pleural. Adenopatías hiliares y mediastínicas de hasta 3 cm .

Impresión:
Signos de neumonia multifocal patrón altamente sugerente de SARS COV 2. Adenopatías hiliares y mediastínicas. Examen negativo para tromboembolismo pulmonar.